Tomografía computada de tórax

Hallazgos:
Reservorio de quimioterapia derecho con extremo distal en vena cava superior. Árbol tráqueo-bronquial principal permeable. Grandes vasos mediastínicos de trayecto y calibre normal, permeables. Aorta con calcificaciones parietales. Placas pleurales calcificadas bilaterales en segmentos anteriores de ambos lóbulos superiores, sin cambios. Nódulo pulmonar de 3 mm en el segmento apical del lóbulo superior derecho, sin cambios. Ya no es visible nódulo de del segmento anterior del LSI, descrito en examen previo. Bandas atelectásicas basales izquierdas. No se observa derrame pleural. No se observa linfonodos mediastínicos aumentados de tamaño. Corazón de tamaño normal. Hernia hiatal por deslizamiento.

Impresión:
Nódulo pulmonar del LSD sin cambios. No se observa nódulo del LSI descrito en examen previo . Placas pleurales sin variaciones. Hernia hiatal por deslizamiento.